Descripción de hallazgos:
Árbol tráqueo-bronquial principal permeable. Pulmones bien insuflados, sin imágenes de condensación ni nódulos. Escasas imágenes de patrón reticular en zonas de declive que podrían en contexto de decúbito. Superficies pleurales y pericardio sin alteraciones. Corazón de tamaño normal. La aorta ascendente mide 46 mm y la aorta descendente 29 mm. Calcificaciones en la válvula aórtica, en la aorta ascendente en su seno coronario izquierdo, en la aorta descendente y en la arteria coronaria descendente anterior. El tronco de la arteria pulmonar mide 37 mm. No se observan linfonodos mediastínicos aumentados de tamaño. Esqueleto torácico sin lesiones.

Impresión:
Dilatación de la arteria ascendente. Ateromatosis cálcica de la aorta ascendente, descendente, válvula aórtica y arteria coronaria descendente anterior. Dilatación del tronco de la arteria pulmonar.